Informe de TC de tórax
Hallazgos: Vía aérea principal permeable. No se observa focos de condensación ni nódulos pulmonares sospechosos, tampoco derrame pleural. Pequeño nódulo de 3 mm en el segmento basal medial del lóbulo inferior derecho, estable desde marzo de 2018. Nódulo calcificado en lóbulo superior derecho, benigno. Grandes vasos mediastínicos permeables y de calibre normal. Placas de ateroma hipodensas en la aorta descendente y calcificadas en la raíz aórtica. Corazón de tamaño normal, no se observa derrame pericárdico. Linfonodos mediastínicos normales. Reservorio de quimioterapia en región pectoral izquierda, con extremo de catéter insinuado vena cava superior. Prótesis mamarias bilaterales. Alteración difusa del esqueleto torácico, por lesiones osteoblásticas múltiples, no se observa fracturas recientes. Pequeño nódulo hipodenso del lóbulo tiroideo derecho.
Impresión: Compromiso osteoblástico difuso, de aspecto secundario, estable. Ateromatosis aortocoronaria. Pequeño nódulo tiroideo.